Hallazgos:
En el territorio vascular pulmonar no se observan defectos de llene que sugieran tromboembolismo. El tronco de la arteria pulmonar principal mide 31 mm. Corazón de tamaño normal. Aorta con calcificaciones en el cayado. Leve derrame pericárdico. Linfonodos hiliares y mediastínicos de tamaño normal. Al comparar con examen anterior ha regresado condensación en el pulmón izquierdo y el derrame pleural de este mismo lado. Persiste una atelectasia cicatricial en el lóbulo superior izquierdo con bronquiectasias y se ha hecho evidente la presencia de algunas otras bronquiectasias en el pulmón izquierdo. Las bronquiectasias de aspecto cicatricial apical derecho no presentan variaciones. Disminución de la densidad del parénquima pulmonar del lóbulo inferior izquierdo con aspecto de cambios obstructivos de la vía aérea. Opacidades nodulares centro lobulillares difusas en el pulmón derecho sugerente de cambios inflamatorios en la vía aérea distal y en la región centro lobulillar. Atelectasia en banda en el segmento posterior del lóbulo inferior derecho. Tubo traqueal bien posicionado. Vía venosa subclavia izquierda con extremo dirigido a cefálico por vena yugular.

Impresión:
Examen sin hallazgos sugerentes de tromboembolismo pulmonar. Atelectasia cicatricial del lóbulo superior izquierdo, con bronquiectasias asociadas. Signos de enfermedad obstructiva de la vía aérea distal. Cambios inflamatorios centro lobulillares en el pulmón derecho. Leve derrame pericárdico. Vía venosa izquierda con extremo a cefálico por vena yugular.